Tomografía computada de tórax

Hallazgos:
Vía aérea principal permeable. No se observa imágenes de condensación. No se observa derrame pleural ni neumotórax. Grandes vasos mediastínicos de calibre y trayecto normales. Corazón de tamaño normal. No se observa linfonodos hiliares ni mediastínicos mayores de 10 mm. Nódulo calcificado hepático de 6 mm. Imágenes focales hipodensas hepáticas y esplénicas de aspecto quístico, la mayor de ellas de 10 mm en el bazo, sin variaciones respecto de examen previo.

Impresión diagnóstica:
Lesiones focales hipodensas hepáticas y esplénicas, probablemente quísticas, sin cambios.